Tomografía computada de tórax
Hallazgos: Catéter de hemodiálisis ingresando por la región supraclavicular izquierda, con trayecto extravascular hasta el espacio pleural y su extremo distal localizado en el espacio pleural posterior del tercio medio del hemitórax izquierdo. No se ve hematomas en relación a dicho catéter. Enfisema de partes blandas en torno al cateter. Catéter venoso subclavio derecho con su extremo distal hacia cefálico a nivel de la vena yugular interna derecha. Trombosis parcial de venas yugulares internas, vena braquiocefálica izquierda y vena cava superior. Defecto de llene en rama arterial segmentaria anterior del LSD, compatible con trombo. Tronco de la arteria pulmonar de 28 mm de diámetro. Relación VD/VI menor a 1. Ambos valores en rango normal. Corazón levemente aumentado de tamaño. Prótesis valvular aórtica, sin colecciones perivalvulares. Se observa un halo subendocárdico difuso de menor realce en el VI. Leve cantidad de líquido pericárdico. Electrodos de estimulación epicárdica. Linfonodos mediastínicos de tamaño conservado. Sonda enteral avanzada hasta el estómago. Leve hidroneumotórax bilateral. Tubo de drenaje pleural izquierdo con su extremo distal a nivel del espacio pleural posterior del tercio medio del hemitórax. Árbol traqueo-bronquial principal permeable. Engrosamiento septal de predominio en lóbulos inferiores, asociado a opacidades pulmonares en vidrio esmerilado y engrosamiento del intersticio axial, que pueden presentarse en el contexto de congestión vascular pulmonar. Opacidades pulmonares de aspecto cicatricial en lóbulos superiores. Esqueleto torácico sin lesiones sospechosas. Suturas metálicas de esternotomía. Líquido libre peritoneal perihepático. Contenido denso vesicular.
Impresión: Catéter de hemodiálisis de trayecto extravascular, con extremo en espacio pleural izquierdo. Catéter venoso subclavio derecho con su extremo en vena yugular interna derecha. Trombosis parcial de venas yugulares internas, vena braquiocefálica izquierda y vena cava superior. Tromboembolismo pulmonar segmentario del LSD, sin signos de sobrecarga ventricular derecha. Leve cardiomegalia. Los hallazgos descritos a nivel del miocardio sugieren hipoperfusión difusa. Leve hidroneumotórax bilateral. Signos de congestión vascular y edema mixto pulmonar. Líquido libre peritoneal perihepático.